Hallazgos:
Vía aérea principal permeable. No han aparecido focos de condensación ni nódulos sospechosos. Pequeñas cisuras accesorias lingular y en LM, sin cambios. Superficies pleurales sin alteraciones. Corazón de tamaño normal. Pericardio fino. Grandes vasos mediastínicos permeables, de calibre normal. No se observan linfonodos mediastínicos aumentados de tamaño. Tampoco se identifica lesiones óseas de aspecto agresivo.

Impresión:
Sin evidencia de diseminación torácica.